TC de tórax

Hallazgos:
Árbol traqueo-bronquial principal permeable. Pulmones sin imágenes de condensación. Fino retículo subpleural en língula. Pequeño foco de relleno alveolar en segmento basal posterior del LII. No se observa nódulos sospechosos. Superficies pleurales y pericardio sin alteraciones. Corazón de tamaño normal. Grandes vasos mediastínicos de trayecto y calibre normales. No se observa linfonodos aumentados de tamaño en mediastino, axila ni en las cadenas mamarias. Esqueleto torácico sin lesiones. Cambios postquirúrgicos de la mama y axila izquierdas, con engrosamiento del plano dermoepidérmico mamario y área nodular de aproximadamente 34 mm en la mama izquierda, todos en contexto de diagnóstico de referencia. Nódulos sólido cervical alto, por detrás del lóbulo tiroideo derecho, de aproximadamente 12 mm.

Impresión:
Sin evidencias de diseminación secundaria. Pequeño foco de relleno alveolar del lóbulo inferior izquierdo, posiblemente de origen inflamatorio. Algunos cambios post actínicos en lóbulo superior izquierdo. Nódulo cervical retrotiroideo, inespecífico, que puede ser mejor caracterizado con ultrasonido.